HALLAZGOS: Arbol traqueo bronquial principal permeable. Cánula de traqueostomía bien posicionada. Sonda enteral por esófago torácico con extremo distal dirigido hacia el abdomen. En ambos pulmones se observa bandas atelectásicas comprometiendo los segmentos basales de los lóbulos inferiores, sin observar un foco de condensación propiamente tal. Tenue aumento de la densidad en vidrio esmerilado parcheado bilateral. No observo derrame pleural. No observo neumotórax. En el mediastino no se observa adenopatías, la aorta es de calibre normal con algunas calcificaciones parietales. La arteria pulmonar se ve aumentada de calibre a nivel del tronco alcanzando 3.5 cm. No observo alteraciones pericárdicas.
IMPRESIÓN: Fenómenos atelectásicos en ambos lóbulos inferiores. Signos de hipertensión pulmonar.